Descripción de hallazgos: Traquea y bronquios permeables, de calibre normal. No se observan focos de condensación ni nódulos sospechosos. Superficies pleurales normales, sin derrame. Aorta torácica y arteria pulmonar de calibre conservado. Corazón de tamaño normal. Linfonodos hiliares y mediastínicos de tamaño normal. No se identifican lesiones óseas. Nódulos tiroideos bilaterales.
Impresión diagnóstica: Sin evidencia de enfermedad neoplásica en el tórax. Bocio nodular.